Tomografía computada de tórax
Hallazgos: Vía aérea principal permeable. Tubo traqueal a 35 mm de la carina. Persiste la atelectasia parcial del lóbulo inferior izquierdo y actualmente sólo se observa algunas atelectasias subsegmentarias basales a derecha. No han aparecido nódulos de carácter sospechoso. Opacidades en vidrio esmerilado parcheadas bilaterales, inespecíficas. Ha disminuido significativamente el derrame pleural derecho, actualmente laminar y persiste en rango leve a izquierda. Grandes vasos mediastínicos permeables. Ya no se observa la dilatación del tronco arteria pulmonar, actualmente mide 27 mm y persiste la leve dilatación de la aorta ascendente, mide 40 mm. Placas de ateroma calcificadas parietales aórticas y de los troncos supraaórticos, sin cambios. Corazón de tamaño conservado. No se observa derrame pericárdico. Dos sondas enterales avanzadas a abdomen. No se observan adenopatías. Catéteres centrales derechos e izquierdo con extremos en vena cava superior. Secuelas de fracturas costales anteriores izquierdas de la cuarta a la sexta costilla. Línea Bocio nodular.
Impresión: Leve derrame pleural izquierdo y laminar a derecha. Atelectasia parcial basal izquierda. Resto sin cambios.